Tomografía computada de tórax

Descripción de hallazgos:
Arteactos de movimiento. Árbol traqueo-bronquial principal permeable. Pulmones adecuadamente insuflados, sin imágenes de condensación, bandas atelectásicas subsegmentarias. Opacidad en vidrio esmerilado en el lóbulo superior izquierdo, inespecífica. Extenso derrame pericárdico. Derrame pleural bilateral asociado a ocos de condensación atelectásicas bibasales.. Corazón de tamaño normal. Grandes vasos mediastínicos de trayecto y calibre normales. No se observan linfonodos mediastínicos aumentados de tamaño. Esqueleto torácico sin lesiones.

Impresión:
Moderado derrame pericardico. Derrame pleural bilateral asociado a focos de condensación atelectásicos. Opacidad en vidrio esmerilado en el LSI, inespecífico.